TOMOGRAFÍA COMPUTADA DE TÓRAX

HALLAZGOS:
Tráquea y árbol bronquial principal permeable. No se identifican imágenes de condensación ni nódulos pulmonares sospechosos. Nódulos calcificados de hasta 8 mm en lóbulo superior izquierdo, benignos. Atelectasias en banda de aspecto cicatricial, asociadas a leve dilatación bronquial en el lóbulo superior izquierdo. Superficies pleurales y pericardio sin alteraciones. Pequeña hernia de Bochdalek derecha. Corazón de tamaño normal. Pericardio sin lesiones. Grandes vasos mediastínicos de trayecto y calibre normal. El tronco de la arteria pulmonar mide 23 mm. Ateromatosis mixta del arco aórtico y en vasos supraaórticos. Linfonodos mediastínicos menores de 10 mm. Espondilosis dorsal. No se observan lesiones óseas de aspecto agresivo en esqueleto torácico.

IMPRESIÓN:
Examen sin evidencia de diseminación torácica de primario conocido. Ateromatosis aórtica y de vasos supraaórticos